DESCRIPCIÓN DE HALLAZGOS:
Árbol tráqueo-bronquial principal permeable. Grandes vasos mediastínicos de trayecto y calibre normal. Pulmones bien insuflados. Enfisema acinar y paraseptal apical derecho, presentes el año 2008, sin cambios significativos. Nodúlo de 4,7 mm de diámetro máximo, en el segmento superior del lóbulo inferior derecho, sin cambios con respecto a control previo. Nodulo de 4 mm en el segmento posterior del lobulo superior derecho, sin cambios con respecto a examen previo. No se observa derrame pleural. No se observa linfonodos mediastínicos aumentados de tamaño. Corazón de tamaño normal. Nodulos hipodensos hepaticos sin cambios.

IMPRESIÓN:
Enfisema centroacinar y paraseptal apical derecho, sin cambios respecto al 2008. Pequeños nódulos pulmonares de aspecto benigno (estables en tamaño en tres años de control).